Informe de TC de tórax

Hallazgos:
Arbol tráqueo bronquial principal permeable. No se observan imágenes de condensación ni nódulos sospechosos. Superficies pleurales y pericárdicas sin alteraciones. Grandes vasos mediastínicos de trayecto y calibre normales. El tronco de la arteria pulmonar mide 26 mm. y la aorta descendente mide 38 mm. Calcificaciones en la pared aórtica distribuidas en la aorta descendente. No se observa calcio en la porción tubular. Calcificaciones en arterias coronarias. Corazón de tamaño normal. Gruesas calcificaciones en la válvula aórtica. No se observan linfonodos mediastínicos mayores a 10 mm. Esqueleto óseo sin lesiones destructivas. La pared del VD se encuentra a 12 mm de la pared esternal en la región de menor diámetro. Arteria mamaria izquierda de la LIMA se encuentra cercana a la región retroesternal, a 5 mm a la altura de la unión del cuerpo con el manubrio esternal. Colelitiasis.

Impresión diagnóstica:
Aterosclerosis aórtica y coronaria según lo descrito. Valvulopatía aórtica.